TC de tórax

Hallazgos:
Vía aérea principal permeable. Elevación del hemidiafragma derecho. No se observa focos de condensación. Atelectasias en banda en lóbulo medio y lóbulos inferiores. No se identifica nódulos sospechosos. Pequeños nódulos pulmonares derechos calcificados, benignos. Derrame pleural laminar bilateral. Placas pleurales a izquierda, algunas calcificadas. Grandes vasos mediastínicos permeables y de calibre normal. Corazón de tamaño conservado, no se observa derrame pericárdico. Linfonodos mediastínicos y axilares de tamaño normal. Esqueleto torácico sin lesiones destructivas.

Impresión:
Derrame pleural laminar bilateral. Placas pleurales izquierdas.